Hallazgos:
Árbol tráqueo bronquial principal permeable. Pulmones sin imágenes de condensación ni nódulos mayores de 3 mm. Bandas atelectásicas en lóbulo medio y lóbulo inferior derecho. Superficies pleurales sin alteraciones. Corazón de tamaño normal. Pericardio sin alteraciones. Grandes vasos mediastínicos de trayecto y calibre conservado. Como variable anatómica la arteria vertebral izquierda nace del arco aórtico. Linfonodo supraclavicular izquierdo de 11 mm de diámetro menor, con centro hipodenso. Esqueleto torácico sin alteraciones. Tiroides aumentada de tamaño, con dos nódulos hipodensos en el lóbulo tiroideo derecho, el mayor de 9 mm. Calcificación de 2 mm en región mamaria derecha,

Impresión:
Linfonodo supraclavicular izquierdo aumentado de tamaño. Bocio nodular.